Informe de TC de tórax
Hallazgos: Tubo endotraqueal con extremo distal a nivel de la carina. Tráquea y bronquios principales permeables. Foco de condensación en el segmento basal posterior del lóbulo inferior izquierdo. Imágenes de vidrio esmerilado bilaterales algo mayor de los ápices. engrosamiento septal liso de predominio perihiliar, que impresiona de aspecto congestivo Leve derrame pleural bilateral de mayor cuantía a derecha Atelectasia subsegmentaria del segmento superior del lóbulo inferior izquierdo Aumento de tamaño de ambas cámaras cardíacas Grandes vasos mediastínicos de trayecto y calibre normales. Ateromatosis cálcica aorto todo coronaria Linfonodos mediastínicos aumentados de tamaño en las cadenas pre y paratraqueales, subcarinales y en ambos hilios. Algunas de ellas calcificadas Espondilosis dorsal. Hemangioma en el cuerpo vertebral de L1.
Impresión: Foco de condensación en el segmento basal posterior del lóbulo inferior izquierdo. Adenopatías mediastínicos y de ambos hilios, controlar. Signos de congestión pulmonar. Leve derrame pleural bilateral mayor a derecha. Atelectasia subsegmentaria del segmento superior del lóbulo inferior izquierdo Cardiomegalia global. Ateromatosis cálcica aorto coronaria.